HALLAZGOS: Examen técnicamente adecuado, con buena opacificación de la arteria pulmonar y sus ramas. Defecto de llene parcial en rama para el segmento basal posterior del lóbulo inferior derecho y de una subsegmentaria. Tronco de la arteria pulmonar de 35 mm de diámetro. Cámaras cardiacas de tamaño conservado, con relación VD/VI < 1. No se observa derrame pericárdico. Aorta de calibre normal, con calcificaciones parietales. No se observan linfonodos mediastínicos ni hiliares aumentados de tamaño. Calcificaciones de algunos de ellos a nivel del hilio izquierdo. Leve derrame pleural bilateral. Árbol traqueo-bronquial principal permeable. Pulmones adecuadamente insuflados, con patrón de mosaico de perfusión difuso. No se observa evidente dilatación de las arterias bronquiales. Leve cantidad de líquido perihepático y periesplénico.
IMPRESIÓN: Tromboembolismo pulmonar segmentario basal derecho. Signos de hipertensión pulmonar. Patrón pulmonar de mosaico de perfusión que pudiese estar en contexto de TEP crónico. Leve derrame pleural bilateral. Ateromatosis aórtica. Leve ascitis.